Informe de TC de tórax
Descripción de hallazgos: Árbol tráqueo-bronquial principal permeable. Pulmones bien insuflados, sin sombras de condensación. Se observan algunas pequeñas áreas de atrapamiento aéreo, engrosamiento intersticial inter e intralobulillar y pequeñas bronquiolectasias por tracción aisladas. Nódulo de 4,4mm en segmento basal lateral del lóbulo inferior derecho. Nódulos de 3,5 y 3mm en segmento basal anterior del lóbulo inferior derecho Grandes vasos mediastínicos de trayecto y calibre normal. No se observa derrame pleural. No se observa linfonodos mediastínicos aumentados de tamaño. Corazón de tamaño normal. Tiroides con nódulos, algunos calcificados, de hasta 6mm.
Impresión: Enfermedad pulmonar intersticial difusa, sin patrón característico. Nódulos pulmonares de naturaleza no precisada. Nódulos tiroídeos calcificados.